Tomografía computada de tórax

Hallazgos:
Árbol traqueo-bronquial principal permeable. El pequeño nódulo del LSD conocido (imagen 120) no presenta cambios significativos de tamaño. No han aparecido otros nódulos sospechosos. No se identifican imágenes de condensación. No se identifica derrame pleural ni neumotórax. Corazón de tamaño normal. Grandes vasos mediastínicos de trayecto y calibre normales. No se observan linfonodos mediastínicos aumentados de tamaño. Esqueleto torácico sin lesiones traumáticas ni destructivas.

Impresión:
Pequeño nódulo pulmonar del LSD, sin cambios.